Informe de TC de tórax
Hallazgos: Arbol traquebronquial principal permeable. Nódulo de 6,8 mm en segmento apical del lóbulo superior derecho. Nódulo de 5,5 mm y otro de 4 mm en segmento anterior de este mismo lóbulo. Nódulo de 4,7 mm en segmento basal lateral del lóbulo inferior derecho, y uno de 5,5 mm en este mismo segmento. Nódulo de 5,2 mm en segmento basal medial del lóbulo inferior derecho. Nódulo de 6,9 mm en segmento lingular inferior. No observo adenopatías mediastínicas. No observo derrame pleural. Reservorio de quimioterapia en pared torácica superior izquierda, extremo distal de catéter a nivel de vena cava superior. Corazón de tamaño normal. Aorta y arteria pulmonar de calibre conservado. No observo alteraciones pericárdicas.
Impresión: Múltiples nódulos pulmonares compatibles con implantes secundarios en el contexto de su enfermedad de base.